Informe de TC de tórax
Hallazgos: Aorta torácica de calibre y trayecto conservados en todos sus segmentos. No se observa hematoma intramural, flap de disección ni cambios inflamatorios perivasculares. No se observa signos de sangrado activo en el tórax. Orígenes de los troncos supraaórticos permeables y de calibre conservado. No se observa defectos de llene en el árbol arterial pulmonar principal compatibles con trombos. Tronco de la arteria pulmonar de calibre normal, mide 24 mm de diámetro. Cámaras cardiacas de tamaño conservado, con relación VD/VI < 1. No se observa derrame pericárdico. Árbol traqueo-bronquial principal permeable, con escasas secreciones traqueales. Atelectasia parcial de los lóbulos inferiores, mayores a izquierda. Moderado derrame pleural bilateral, mayor a izquierda, con densidad de agua, mayor que en tomografía del 21 de diciembre. No se observa adenopatías mediastínicas, hiliares ni axilares. Nódulos hipodensos tiroideos bilaterales. Catéter central izquierdo con extremo distal en vena cava superior. Prácticamente han desaparecido las masas de partes blandas paravertebrales y de la pared torácica. Esqueleto sin lesiones infiltrativas.
Impresión: Derrame pleural moderado bilateral, mayor a izquierda. Resolución casi completa de masas de partes blandas paravertebrales y de pared torácica. Resto sin cambios significativos.